HALLAZGOS: Árbol traqueo-bronquial principal permeable. Pequeño defecto de llene traqueal alto que corresponder a escasa mucosidad. Nódulo pulmonar en segmento apical derecho, con calcificación central, de 10 mm de diámetro, con algunas imágenes lineales retractiles, compatible con un granuloma calcificado. Leve disminución de volumen en el lóbulo inferior izquierdo y algunas dilataciones bronquiales leves. Bandas atelectásicas múltiples basales izquierdas y escasas basal derecha. No se observa focos de condensación. Corazón de tamaño normal. No se observa derrame pericárdico. Grandes vasos mediastínicos de calibre y trayecto conservados. No se observa linfonodos mediastínicos aumentados de tamaño. Esqueleto torácico sin lesiones traumáticas ni infiltrativas. En tercio inferior de hemitórax derecho se observa lesión nodular de 17 mm de diámetro, subcutánea, posiblemente quística. Pequeña lesión lipomatosa de pared torácica derecha
IMPRESIÓN DIAGNÓSTICA: Nódulo pulmonar apical derecho calcificado benigno. Bandas atelectásicas bibasales.